Tomografía computada de tórax

Hallazgos:
Árbol traqueo-bronquial principal permeable. Focos de condensación que comprometen casi la totalidad de los lóbulos inferiores. Engrosamiento del intersticio peribroncovascular, asociado a vidrio esmerilado y engrosamiento septal liso bilateral. Leve derrame pleural bilateral, mayor a derecha. Corazón de tamaño normal. No se observa derrame pericárdico. Linfonodos mediastínicos paratraqueales superiores e inferiores de hasta 10 mm. Linfonodos axilares bilaterales y retropectorales izquierdos de hasta 13 mm. Esqueleto torácico sin lesiones traumáticas ni destructivas. Catéter venoso central derecho con extremo distal en vena cava superior.

Impresión diagnóstica:
Focos de condensación de lóbulos inferiores. Signos de edema pulmonar. Leve derrame pleural bilateral, mayor a derecha. Pequeñas adenopatías mediastínicas y axilares bilaterales y retropectorales izquierdas.